Descripción de hallazgos:
Vía aérea central principal permeable. Pulmones adecuadamente insuflados, sin imágenes de condensación ni nódulos pulmonares sospechosos. Superficies pleurales y pericardio sin alteraciones. Grandes vasos mediastínicos de calibre y trayecto normales. Corazón de tamaño normal. No se observa linfonodos mediastínicos mayores de 10 mm. Esqueleto torácico sin lesiones agresivas evidentes.

Impresión diagnóstica:
Estudio sin hallazgos patológicos.